Hallazgos: Síndrome febril sin foco, accidente cerebrovascular reciente. Hallazgos. Examen limitado por adquisición en espiración y artefacto de movimiento respiratorio. Vía aérea principal permeable. No se observa focos de condensación. Atelectasias bibasales, con mayor compromiso a izquierda. Leve derrame pleural izquierdo. Grandes vasos mediastínicos permeables y de calibre conservado. Placas de ateroma calcificadas parietales aórticas. Corazón con dilatación de la aurícula izquierda. Calcificación en arterias coronarias. No se observa derrame pericárdico. No se observaron adenopatías. Sonda enteral avanzada a abdomen. Catéter central derecho con extremo distal en vena cava superior. Acentuados cambios degenerativos glenohumerales bilaterales, adyacente a la articulación glenohumeral izquierda se observa aumento de volumen de las partes blandas, con algunas imágenes líquidas y calcificaciones. No se observa lesiones óseas de carácter agresivo.
Impresión diagnóstica: Leve derrame pleural izquierdo. Ateromatosis aórtica y coronaria. Signos de bursitis glenohumeral izquierda.